TC de tórax
Hallazgos: Vía aérea principal permeable. Masa pulmonar del segmento posterior del lóbulo superior derecho de 73 mm en su diámetro mayor, de bordes bien definidos e irregulares, que retrae la cisura mayor y oblitera el lumen del bronquio al segmento homónimo. No se observa extensión hiliar y mediastínica. Respeto de los planos musculares y óseos de la pared torácica. Opacidades en vidrio esmerilado de distribución peribroncovascular en el lóbulo superior izquierdo. Múltiples nódulos centrolobulillares, algunos en vidrio esmerilado, o con morfología de árbol en brote que se distribuyen preferentemente en los lóbulos inferiores y en la língula. Opacidades a atelectásicas en los lóbulos inferiores, mayor a izquierda. Leve enfisema centrolobulillar y paraseptal. Derrame pleural laminar bilateral. No se observa neumotórax. El VI aumentado de tamaño con disminución del grosor de la pared inferior. Calcificaciones de las arterias coronarias. No se observa derrame pericárdico. Grandes vasos mediastínicos de trayecto y calibre normal. Placas de ateroma calcificadas de la aorta ascendente, arco aórtico y porción descendente. Ganglios paratraqueales e hiliares izquierdos levemente aumentados de tamaño, de hasta 10 mm. Esqueleto torácico sin lesiones traumáticas ni destructivas. Cambios degenerativos de la columna dorsal.
Impresión: Masa pulmonar derecha de aspecto neoplásico. Focos de vidrio esmerilado y numerosos nódulos centrolobulillares bilaterales, mayor a izquierda, con aspecto de un compromiso infeccioso. Adenopatías mediastínicas e hiliares izquierdas. Mínimo derrame pleural bilateral. Cardiomegalia. Ateromatosis aortocoronaria.